Hallazgos: Tumor de fosa posterior, control post operatorio. Se cuenta con examen del 27 de julio. Hallazgos. Vía aérea principal permeable. Tubo traqueal a 47 mm de la carina. Leve engrosamiento bronquial difuso. Ha aparecido extenso foco de condensación que compromete el lóbulo inferior derecho y otras opacidades de relleno alveolar más pequeñas en el segmento posterior del lóbulo superior derecho y en los segmentos basales del lóbulo inferior izquierdo. Cambios de aspecto secuelar postquirúrgico en el lóbulo superior izquierdo. Leve enfisema pulmonar paraseptal. Sin cambios los pequeños nódulos del segmento lateral del lóbulo medio (157) y del segmento basal lateral del lóbulo inferior izquierdo (158). Calcificaciones vasculares en el lóbulo inferior izquierdo. No se observa derrame pleural ni neumotórax. Grandes vasos mediastínicos de calibre normal. Corazón de tamaño normal. No se observa derrame pericárdico. No se observaron adenopatías. Sonda enteral avanzada a estómago. Sin lesiones óseas de carácter agresivo. Líquido peritoneal laminar perihepático. Catéter central de inserción periférica izquierdo con extremo en vena subclavia izquierda. Trayecto de catéter de derivación subcutáneo en el hemitórax derecho.
Impresión: Focos de condensación bilaterales de predominio en el lóbulo inferior derecho, compatibles con neumonía. Pequeños nódulos pulmonares bilaterales sin cambios. Leve cantidad líquido libre peritoneal.